Informe de TC de tórax
Hallazgos: Árbol tráqueo bronquial principal permeable. Extenso enfisema pulmonar, de predominio paraseptal, con mayor compromiso hacia los lóbulos superiores, asociado a bulas apicales bilaterales de hasta 10 cm. Foco de condensación que compromete los segmentos superior, basal posterior y basal lateral del lóbulo inferior derecho, con algunas áreas de vidrio esmerilado periféricas. No se observa nódulos sospechosos. Superficie pericárdica y pleural sin alteraciones. Corazón de tamaño normal. Grandes vasos mediastínicos de trayecto y calibre normales. Múltiples adenopatías en los grupos ganglionares paratraquales inferiores, subcarinales, paraesofágicos, retrocrurales derechos e hiliares bilaterales de hasta 25 mm en la región subcarinal, algunas dispuestas en conglomerados. Esqueleto torácico sin lesiones agresivas.
Impresión: Extensa condensación de lóbulo inferior izquierdo, que pudiera ser de origen inflamatorio o neoplásico. Adenopatías mediastínicas e hiliares bilaterales. Severo enfisema pulmonar asociado a bulas.